TC de tórax

Hallazgos:
Árbol traqueo-bronquial principal permeable. Pulmones sin imágenes de condensación. Nódulo pulmonar sólido de 5 mm (imagen 70) en el segmento la apical del LSD. Superficies pleurales y pericardio sin alteraciones. Corazón de tamaño normal. Grandes vasos mediastínicos de trayecto y calibre normales. No se observa linfonodos mediastínicos aumentados de tamaño. Linfonodos axilares bilaterales y retropectorales levemente aumentados de tamaño hasta 12 mm. Esqueleto torácico sin lesiones destructivas ni infiltrativas evidentes. Pequeño nódulo tiroideo izquierdo hipodenso de 5 mm.

Impresión diagnóstica:
Pequeñas adenopatías axilares, inespecíficas. Nódulo pulmonar del lóbulo superior derecho, de naturaleza indeterminada. Pequeño nódulo tiroideo izquierdo.